Tomografía computada de tórax

Hallazgos:
Árbol traqueo-bronquial principal permeable. Las opacidades en vidrio esmerilado y reticulares en ambos pulmones, de distribución periférica, con mayor compromiso de los lóbulos inferiores, asociado a bronquiectasias y bronquiolectasias de predominio basal han aumentado levemente en la língula y lóbulos inferiores. La extensión del compromiso intersticial pulmonar es mayor de 20%. El nódulo pulmonar solido de 7 mm en el lóbulo medio sin cambios respecto (imagen 140). No se aprecia imágenes de condensación. Pericardio sin alteraciones, pleura sin derrame. Corazón de tamaño normal. Grandes vasos mediastínicos de trayecto y calibre normales. Placas de ateroma calcificadas parietales aórticas. Adenopatía de 14 mm subaórtica, sin cambios. No se observa lesiones en esqueleto torácico traumáticas o destructivas. Esófago distal levemente dilatado y pequeña hernia hiatal por deslizamiento. Lesiones hepáticas y renales izquierdas hipodensas, de aspecto quístico similares a estudio previo.

Impresión:
Enfermedad pulmonar difusa fibrosa con patrón NSIP fibroso, con leve progresión respecto a examen previo. Nódulo pulmonar derecho sin cambios respecto a estudio previo. Ateromatosis aórtica. Pequeña hernia hiatal.